Tomografía computada de tórax

Descripción de hallazgos:
Traquea permeable, con tubo endotraqueal a 5 cm de la carina. Ocupación del bronquio derecho por material espumoso compatible con secreciones. Atelectasia casi completa del pulmón derecho. Derrame pleural bilateral de moderada cuantía. Hojas pleurales engrosadas a derecha. Condensación con broncograma aereo del lóbulo inferior izquierdo. En segmentos apicoposterior y lingular del lóbulo superior izquierdo se observan opacidades difusas en vidrio esmerilado asociado a engrosamiento septal. Banda atelectásica en segmento lingular. Grandes vasos mediastínicos de trayecto y calibre normal. Placas calcificadas en aorta y arterias coronarias. Adenopatías mediastínicas, prevasculares, paratraqueales, subaorticas. Ganglios hiliares izquierdos calcificados. Corazón aumentado de tamaño. Derrame pericardico leve. Catéter doble lumen por subclavia derecha con extremo distal en aurícula derecha. Línea venosa subclavia izquierda con extremo distal en vena cava superior. Los cortes abdominales muestran ascitis.

Impresión:
Derrame pleural bilateral, engrosamiento pleural derecho. Atelectasia con oclusión bronquial del pulmón derecho. Condensación del LII. Adenopatías mediastínicas. Ascitis.